TC de tórax

Hallazgos:
Árbol traqueo-bronquial principal permeable. Se observa leve engrosamiento bronquial y del intersticio peri broncovascular. Múltiples Opacidades nódules centrolobulillares, mal definidas, confluentes y en vidrio esmerilado en el segmento posterior del lóbulo superior derecho, segmento superior y basal del posterior del lóbulo inferior derecho y segmentos basales del lóbulo inferior izquierdo. No se observan imágenes de condensación. Superficies pleurales y pericardio sin alteraciones. Corazón levemente aumentado de tamaño. Grandes vasos mediastínicos de trayecto normal. Aumento de calibre de la aorta descendente en su segmento proximal, mide 38 mm. Calcificaciones en los vasos supraaórticos, arco aórtico y aorta descendente. No se observan linfonodos mediastínicos aumentados de tamaño. Esqueleto torácico sin lesiones traumáticas ni infiltrativas evidentes.

Impresión diagnóstica:
Múltiples nódulos centrolobulillares en el lóbulo superior e inferior derecho y lóbulo inferior izquierdo. Dentro de sus diuagnósticos diferenciales pueden corresponder a signos de alveolitis de causa inhalatoria, foco de condensación o focos de hemorragia alveolar. Dilatación aneurismática de la aorta descendente.